Informe de TC de tórax

Hallazgos:
Se logra adecuado contraste a nivel de arteria pulmonar y sus ramas segmentarias. No se identifican defectos de llene endoluminales compatibles con trombos. Arteria pulmonar de calibre normal, mide hasta 24 mm de diámetro máximo. La relación ventrículo derecho - ventrículo izquierdo es menor a 1 y no se observa desviación del tabique interventricular hacia la izquierda. Aorta torácica y troncos arteriales supra aorticos de calibre normales y permeables. Corazón de tamaño normal, sin derrame pericardico. Árbol tráqueo-bronquial principal de calibre normal y permeable. Pulmones bien insuflados, sin signos de neumotórax. Leve derrame pleural bilateral, mayor a derecha. Con opacidades en vidrio esmerilado en segmentos básales posteriores bilaterales. No se observa linfonodos mediastínicos mayores a 10 mm.

Impresión diagnóstica:
Examen negativo para tromboembolismo pulmonar actual. Leve derrame pleural bilateral, mayor a derecha, asociado a opacidades segmentarias posteriores bibasales.